Informe de TC de tórax
Hallazgos: Árbol tráqueo-bronquial principal permeable. Masa centrada en el mediastino anterior izquierdo, que se extiende al parénquima pulmonar del segmento anterior del LSI, lobulada, de bordes parcialmente definidos, que realza heterogéneamente con el contraste, presentando algunas áreas hipodensas en la periferia, mide aproximadamente 45 x 32 x 37 mm en sus principales diámetros. Esta lesión contacta el manubrio esternal, el primer cartílago costal izquierdo, el arco aórtico y el pericardio superior, sin un claro plano de clivaje de estas estructuras. La masa infiltra el tronco venoso braquicefálico izquierdo en su segmento superior, con ausencia de flujo a ese nivel y presencia de pequeñas ramas colaterales venosas del mediastino superior. La vena yugular interna izquierda es de menor tamaño que su contralateral. El resto de los grandes vasos mediastínicos son de trayecto y calibre normal. Linfonodos mediastínicos paratraqueales inferiores bilaterales de hasta 8 mm en el eje menor, sin embargo, en la región paratraqueal inferior izquierda se encuentran agrupados. Importante ascenso del hemidiafragma izquierdo, que determina moderada disminución de volumen pulmonar ipsilateral con atelectasia parcial de la língula y del LII. Se identifica 5 nódulos pulmonares, cuatro en el segmento posterior del LII de base pleural (imágenes 139, 143 y 157) de hasta 8 mm y un quinto nódulo de 10 mm en la língula (imagen 130). No se observa derrame pleural. Corazón de tamaño normal. Ateromatosis calcificada en el arco aórtico No se observan lesiones óseas traumáticas o destructivas. En el segmento hepático IVa, se observa una lesión focal hipovascular de 17 mm. Quiste aspecto simple cortical renal derecho.
Impresión: Masa de aspecto neoplásico mediastínica anterior izquierda, según lo descrito, con signos de parálisis diafragmática ipsilateral, posiblemente por infiltración del nervio frénico. Pequeñas adenopatías paratraqueales inferiores izquierda. Nódulos pulmonares izquierdos, que pueden corresponder a implantes secundarios. Ateromatosis calcificada en el arco aórtico. Lesión focal hepática derecha de naturaleza indeterminada.